Informe de TC de tórax

Hallazgos:
Tráquea y bronquios principales permeables. Múltiples nódulos y masas pulmonares de distribución aleatoria y de distintos tamaños, el mayor de ellos en el segmento posterior del lóbulo inferior izquierdo, que mide 48 mm. Respecto a estudio precedente de la nódulo muestra mayor tamaño y son más abundantes. Atelectasias basales bilaterales. Leve derrame pleural bilateral, mayor a derecha, donde se asocia a un engrosamiento nodular de la pleura, más evidente hacia el seno costofrénico, donde presenta invasión de la pared torácica, con compromiso de costilla adyacente. Drenaje percutáneo multi propósito intercostal bajo derecho con extremo en relación al derrame. Corazón de tamaño normal. En la región apical del VD se observa un defecto redondeado entre las trabéculas que puede corresponder a trombo, de aproximadamente 10 mm. Calcificaciones coronarias. Cambios propios de cirugía de revascularización miocárdica. Defecto de llene neto de rama arterial pulmonar para el segmento basal posterior del lóbulo inferior derecho, compatible con tromboembolismo. Grandes vasos del mediastino permeables, de calibre normal. Ateromatosis aórtica calcificada. Múltiples adenopatías cervicales inferiores bilaterales, prevasculares, peri aórticas, subcarinales, hiliares bilaterales, estas últimas producen estenosis filiforme del bronquio de lóbulo medio. También se observan adenopatías cardiofrénicas y retrocrurales de hasta 18 mm. Suturas de esternotomías continuas. Colelitiasis.

Impresión diagnóstica:
Múltiples metástasis pulmonares, nodales, pleurales y mediastínicas. Tromboembolismo pulmonar, imagen sugerente de trombo en VD, según lo descrito. Enfermedad ateromatosa coronaria operada.